TC de tórax
Hallazgos: Arteria pulmonar en su tronco, ramas derecha e izquierda permeables, de calibre conservado, sin defectos de llene sugerentes de trombo. Diámetro de arteria pulmonar en la bifurcación 2,4cm. No hay defectos de llene evidentes en forma categorica en ramas segmentarias. Aorta torácica y ramas principales, de configuración habitual, permeables. Calibre conservado. Algunas placas ateromatosas calcicas sin estenosis significativa en arco aortico. Vena cava superior permeable. Dos catéteres venosos centrales yugulares internos, uno con extremo distal en vena cava superior, el izquierdo en tronco venoso braquicefalico. Corazon con limitacion en la evaluacion por hipoinsuflación. Tamaño impresiona en limite normal alto. No hay derrame pericardico. Relacion VD:VI menor a 1. Traquea y bronquios principales permeables. Tubo endotraqueal con extremo distal a 1,6 cm de la carina. Pulmones hipoinsuflados. Condensación de segmentos basales excepto del superior del lóbulo inferior derecho y subsegmentaria basal izquierda. engrosamiento del intersticio periferico bibasal. Tenue opacidad en vidrio esmerilado bibasal. Derrame pleural laminar bilateral. No hay adenopatias ni masas mediastínicas. Sonda enteral en esófago.
Impresión: Estudio sin evidencias de tromboembolismo pulmonar. Enfermedad ateromatosa calcica de aorta toracica de leve cuantia, sin estenosis significativa. Signos de edema intersticial pulmonar bilateral. Derrame pleural bilateral laminar con condensación subsegmentaria bibasal mayor a derecha.